Informe de TC de tórax
Descripción de hallazgos: Árbol traqueo-bronquial principal permeable. Pulmones sin imágenes de condensación. Opacidad nodular de 6 mm en el LID (imagen 202), con aspecto de cruce vascular. Pequeños nódulos calcificados o miden menos de 2 mm. No se observa nódulos mayores de 5 mm. Atelectasias bibasales. Moderado derrame pleural derecho. Corazón de tamaño normal. Pericardio sin alteraciones. Grandes vasos mediastínicos de trayecto y calibre normales. Linfonodos paracardíacos derechos de hasta 7 mm. No se observa otros linfonodos mediastínicos aumentados de tamaño. Esqueleto torácico sin lesiones destructivas. Se aprecia tejido mamario bilateral, posiblemente en contexto de daño hepático crónico.
Impresión: Derrame pleural derecho moderado. Pequeñas adenopatías paracardíacas derechas, inespecíficas.